Tomografía computada de tórax

Descripción de hallazgos:
Corazón y vasos del mediastino de calibre y trayecto normal, no observo adenopatías mediastínicas. Pleura, pericardio sin alteraciones. Ateroma leve del arco aórtico y aorta descendente, no complicados. La tráquea, y bronquios principales permeables, pulmones insuflados, sin imágenes de condensación. Pequeño nódulo peribronquial de 4 mm en el lóbulo medio (imagen 188). No se demuestran lesiones infiltrativas del esqueleto en el tórax. Reservorio en pared torácica superior derecha con extremo distal del catéter en aurícula derecha.

Impresión:
Pequeño nódulo pulmonar indeterminado.